Hallazgos: Cánula de traqueostomía bien posicionada. Tráquea y bronquios principales permeables. En el parénquima pulmonar se observa foco de condensación asociado a disminución de volumen del lóbulo inferior izquierdo y bandas de aspecto atelectásico en la base pulmonar derecha. No observo signos de enfermedad pulmonar intersticial. No observo derrame pleural. Las estructuras vasculares mediastínicas son de calibre normal. Corazón de tamaño normal, no hay derrame pericárdico. No se observa adenopatías hiliares ni mediastínicas. El esófago torácico presenta dos sondas en su interior, ambas con extremo distal dirigido hacia el abdomen.